TC DE TÓRAX
HALLAZGOS: Defectos de llenado centrales que determinan dilatación de las ramas de la arteria pulmonar para el segmento apical y anterior del LSD y otro en la rama para el segmento basal anteromedial del LII, compatibles con trombos. Tronco de la arteria pulmonar mide 30 mm. Cámaras cardíacas de tamaño conservado, con relación VD/VI menor a 1. No se observa derrame pericárdico. Aorta torácica de calibre conservado. Árbol traqueobronquial principal permeable. Algunas secreciones mucosas en la tráquea. Atelectasia en segmentos basales de lóbulos inferiores y lóbulo medio. Nódulo pulmonar de 4 mm en el segmento anterior del LSI (imagen 109). Tubo de drenaje pleural derecho con extremo distal en cisura mayor derecha. Tubo de drenaje pleural izquierdo con extremo distal en superficie pleural superior izquierda. Derrame pleural derecho moderado, con densidad líquida. Derrame pleural izquierdo laminar. Dos pequeños nódulos ovalados de la pleura mediastínica derecha, de 8 y 9 mm, inespecíficos. No se observa linfonodos mediastínicos aumentados de tamaño. Hernia hiatal por deslizamiento. Sin lesiones óseas de aspecto agresivo.
IMPRESIÓN: Tromboembolismo pulmonar agudo bilateral de ramas segmentarias, sin signos de sobrecarga ventricular derecha. Derrame pleural derecho moderado e izquierdo laminar. Pequeño nódulo pulmonar izquierdo de naturaleza indeterminada. Hernia hiatal.